Descripción de hallazgos: Adecuada insuflación pulmonar. Árbol traqueo bronquial principal permeable. Persisten imágenes de opacidades en vidrio esmerilado del parénquima pulmonar, de distribución periférica con bronquiectasias por tracción y reticulado sin claro predominio en el eje cráneo caudal y sin panalización. Al comparar con examen anterior ha disminuido levemente el vidrio esmerilado. Nódulo de 6 mm diámetro adosado a la cisura menor, sin cambios con examen previos. Nódulo de 5 mm, de aspecto sólido, en el segmento basal anterior del lóbulo inferior derecho, sin cambios. Nódulo calcificado de 2 mm en el segmento póstero-basal del lóbulo inferior izquierdo, sin cambios con examen previo. No se observan focos de condensación ni masas. Linfonodos mediastínicos menores de 1 cm de diámetro menor. Corazón y grandes arterias de configuración normal. La aorta ascendente mide 20 mm y la descendente 16 mm. La arteria pulmonar principal mide 23 mm. Engrosamiento y derrame pericárdico laminar. No se observa derrame pleural ni neumotórax. Dilatación esofágica sin una masa evidente.
Impresión: Hallazgos compatibles con enfermedad pulmonar difusa asociado a colagenopatía con leve disminución del vidrio esmerilado al comparar con examen previo. Nódulos pulmonares de naturaleza indeterminada, sin cambios. Dilatación esofágica. Engrosamiento y leve derrame pericárdico.